Hallazgos: Vía aérea principal permeable. Engrosamiento difuso de las paredes bronquiales. Aumento del diámetro anteroposterior de la tráquea. Enfisema pulmonar centrolobulillar confluente. Engrosamientos pleuroparenquimatosos apicales bilaterales. Algunos nodulillos centrolobulillares pequeños en los lóbulos superiores, que han disminuido significativamente. Ha aparecido una opacidad pulmonar focal de 12 mm en el segmento apical del lóbulo superior derecho (52), una opacidad pulmonar focal triangular de aproximadamente 16 mm en el lóbulo superior izquierdo y nódulos pulmonares sólidos de 7 mm en el segmento basal posterior del lóbulo inferior derecho (186) y en el segmento basal anteromedial del lóbulo inferior izquierdo de 8 mm (186). También ha aparecido un foco de relleno alveolar y vidrio esmerilado en el segmento apicoposterior del lóbulo superior izquierdo (41) y un foco de esmerilado en el segmento superior del lóbulo inferior derecho (126). No se observa derrame pleural. Grandes vasos mediastínicos de calibre normal. Corazón de tamaño normal, no se observa derrame pericárdico. Pequeñas calcificaciones coronarias. Muy pequeña hernia hiatal por deslizamiento. Sin lesiones óseas de carácter destructivo. Atrofia renal derecha. Disminución difusa de la densidad hepática compatible con esteatosis.
Impresión: Extenso enfisema pulmonar. Aparición de focos de relleno alveolar, vidrio esmerilado, nódulos y opacidades focales bilaterales, que pudieran ser de origen inflamatorio. Se sugiere controlar. Significativa disminución de los pequeños nódulos de los lóbulos superiores. Ateromatosis coronaria.